TC de tórax
Hallazgos: Tráquea permeable. El lóbulo medio se encuentra completamente atelectásico y el parénquima reemplazado por un tejido hipodenso que determina abombamiento de las cisuras y se asocia a oclusión del bronquio para dicho lóbulo. No se logra reconocer una lesión focal en su espesor en este estudio no contrastado. Múltiples adenopatías mediastínicas paratraqueales inferiores derechas, subcarinales, paraesofágicas, paraaórticas y retrocrurales bilaterales de hasta 20 mm en el eje menor. En el hilio pulmonar derecho se observa de masa con densidad partes blandas de 39 x 25 mm. También hay múltiples adenopatías cervicales inferiores izquierdas, dispuestas en un conglomerado que mide aproximadamente 37 x 68 mm en su mayores dimensiones en el plano axial. Múltiples nódulos pulmonares bilaterales, de distribución al azar, de distintos tamaños, lobulados, el mayor en el lóbulo superior derecho, mide 22 mm. No se observan focos de condensación. No se observa derrame ni engrosamientos pleurales. Corazón de tamaño conservado. Grandes vasos del mediastino de calibre normal. Ateromatosis coronaria y aórtica. No se observan lesiones óseas destructivas. Algunos focos escleróticos en esternón y cuerpos vertebrales dorsales, que pueden corresponder a focos de enostosis.
Impresión diagnóstica: Atelectasia del lóbulo medio, con oclusión del bronquio lobar, posiblemente secundaria a lesión neoplásica. Masa hiliar derecha que puede corresponder a adenopatía o a lesión primaria. Múltiples adenopatías mediastínicas y cervicales inferiores izquierdas. Nódulos pulmonares bilaterales compatibles con implantes secundarios. Ateromatosis cálcica aortocoronaria.